Hallazgos: La aorta ascendente tiene un diámetro de 34 mm y la aorta descendente 30 mm. No hay calcificaciones en la aorta ascendente. Calcificación moderada del arco aórtico de predominio en curvatura menor. Calcificación moderada de los vasos coronarios. Corazón aumentado de tamaño. Pericardio fino, con mínimo derrame sin calcificaciones. No hay contacto directo de la tabla interna del esternón con estructuras cardíacas o vasculares mayores. Vía aérea central permeable. Pulmones insuflados, engrosamiento liso difuso de los septos interlobulillares, consistente con edema intersticial. Fenómenos hipoventilatorio basal bilateral. Las imágenes de abdomen superior se aprecia cálculos en la vesícula.
Impresión: Ateromatosis aortocoronaria. Cardiomegalia. Signos de edema pulmonar intersticial. Colelitiasis.